TOMOGRAFÍA COMPUTADA DE TÓRAX

DESCRIPCIÓN DE HALLAZGOS:
Tráquea y bronquios principales permeables. Opacidades retráctiles en los vértices pulmonares de aspecto residual. No observo nódulos pulmonares ni signos de linfangitis. Nodulillo subpleural triangular en el segmento lateral del lóbulo medio, con aspecto de un linfonodo intrapulmonar.

IMPRESIÓN:
Control de neoplasia mamaria, que no muestra evidencia de diseminación torácica. Pequeño nódulo pulmonar en lóbulo medio con aspecto de un linfonodo.